Descripción de hallazgos: Nódulos pulmonares sin cambios al comparar con estudio previo. No se observan focos de condensación. No se observa derrame pleural. Grandes vasos mediastínicos y corazón sin cambios. Linfonodos hiliares y mediastínicos de tamaño normal. Tiroides de estructura heterogénea.
Impresión diagnóstica: Nódulos pulmonares estables.